Descripción de hallazgos:
Tráquea y bronquios permeables. No se observan focos de condensación o nódulos. No se observa derrame pleural. Arteria pulmonar y aorta torácica de calibre conservado. Corazón de tamaño normal. No se observan adenopatías mediastínicas o hiliares. Linfonodos cervicales inferiores y axilares normales. Estructura ósea sin lesiones destructivas o infiltrativas.

Impresión:
Examen sin hallazgos sugerentes de diseminación en el tórax.